TC de tórax

Hallazgos:
Aorta torácica de calibre normal, sin áreas de estenosis ni defectos de llenado. Corazón de tamaño normal. El tronco de la arteria pulmonar se observa dilatado, mide 32 mm de diámetro. No se observan adenopatías mediastínicas. No hay derrame pleural o derrame pericárdico. Tráquea y vía aérea principal permeable, de calibre normal. Pulmones adecuadamente insuflados. No se observan focos de condensación pulmonar. Pequeño nódulo de 4 mm en relación a la cisura menor, probablemente linfonodo intrapulmonar. Nódulo de 3 mm en el segmento superior del lobulo inferior derecho. Nódulo de 3 mm en el segmento apicoposterior del lobulo superior izquierdo.

Impresión diagnóstica:
Sin evidencias de coartación aortica. Pequeños nódulos pulmonares de naturaleza indeterminada.